Informe de TC de tórax
Descripción de hallazgos: Catéter de hemodiálisis tunelizado derecho, con su extremo distal en aurícula derecha. Leve enfisema de partes blandas en relación al ingreso del catéter. Árbol tráqueo-bronquial principal permeable. Pulmones sin imágenes de condensación. En el segmento anterior del LSD, se observa nódulo sólido paracisural, que mide 6 mm. No se observan otros nódulos mayores a 4 mm. Atelectasias subsegmentarias bibasales, algo mayores a izquierda. No se observa derrame pleural. Grandes vasos mediastínicos de trayecto y calibre normal. No se observa linfonodos mediastínicos aumentados de tamaño. Corazón de tamaño normal.
Impresión diagnóstica: Examen sin hallazgos significativos.